TC de tórax
Hallazgos: Corazón y grandes vasos del mediastino de calibre y trayecto conservado. Calcificaciones del arco aórtico y arterias coronarias. Corazón de tamaño normal. No observo adenopatías en mediastino, o los hilios pulmonares. Tráquea, bronquios principales permeables. Pulmones adecuadamente insuflados, no se demuestra nódulos pulmonares sospechosos. Mínimo enfisema en lóbulos superiores. En el esqueleto torácico no se demostró lesiones destructivas.
Impresión: Ateromatosis aortocoronaria. Mínimo enfisema pulmonar.